Informe de TC de tórax
Hallazgos: Árbol traqueo bronquial principal permeable. Pulmones insuflados., no se observan focos de condensación Atelectasias subsegmentarias lingularess y en lóbulo inferior izquierdo. Nódulo solido de 5 mm en el lóbulo superior derecho (imagen 51). Nódulo en vidrio esmerilado de 4 mm.en el segmento anterior del lóbulo superior izquierdo (imagen 51). Nódulos sólidos de 6 mm (imagen 64) , de 4 mm (imagen 86) y de 5 mm (imagen 87) , en el lóbulo inferior derecho. Superficies pleurales y pericardio sin alteraciones. Grandes vasos mediastínicos de calibre y trayecto conservados. La arteria pulmonar mide 23 mm. Ateromatosis cálcica aórtica y de vasos supra aórticos. Corazón de tamaño conservado. Calcificaciones en el plano valvular aórtico. Nódulo tiroideo izquierdo, parcialmente calcificado. No se observan linfonodos mediastínicos aumentados de tamaño. Cambios post quirúrgicos del esófago inferior con una anastomosis esófago enteral y sutura metálica a este nivel. Cambios degenerativos de columna dorsal. No se observan lesiones óseas traumáticas ni sustitutivas del esqueleto torácico.
Impresión diagnóstica: Nódulos pulmonares bilaterales de naturaleza indeterminada. Atelectasias subsegmentarias pulmonares izquierdas. Ateromatosis de vasos supra aórticos y aorta. Nódulo tiroideo izquierdo.